TOMOGRAFÍA COMPUTADA DE TÓRAX

HALLAZGOS:
Árbol traqueobronquial principal permeable. Nódulo pulmonar sólido de 2 mm en el segmento lateral del LM ya presente en estudio previo (imagen 164). No se observa otros nódulos pulmonares sospechosos. Parénquima pulmonar sin imágenes de condensación. Superficies pleurales y pericardio sin alteraciones. Corazón de tamaño normal. Grandes vasos mediastínicos de trayecto y calibre normales. No se observa linfonodos mediastínicos aumentados de tamaño. No se aprecia lesiones óseas traumáticas ni destructivas. Nódulo subcutáneo dorsal alto, paramediano izquierdo, con densidad de líquido, que puede corresponder a un quiste inclusión epidérmica.

IMPRESIÓN DIAGNÓSTICA:
Pequeño nódulo pulmonar derecho, inespecífico, estable en tamaño.